Descripción de hallazgos:
Síndrome hipereosinofílico, tres accidentes cerebrovasculares, sospecha de vasculitis versus paraneoplásico. Hallazgos. Adquisición en espiración. Vía aérea principal permeable, con secreciones en el lumen del bronquio fuente derecho. No se observa focos de condensación ni nódulos de aspecto sospechoso. Pequeño nódulo de 3 mm en el segmento apical del lóbulo superior derecho (82). Trazas de enfisema centrolobulillar. Opacidades en vidrio esmerilado bibasales posteriores de aspecto hipoventilatorio. No se observa derrame pleural. Tiroides con nódulos hipodensos bilaterales pequeños. Grandes vasos mediastínicos permeables y de calibre conservado. Corazón de tamaño normal, no se observa derrame pericárdico. Algunos linfonodos cervicales inferiores izquierdos y prevasculares izquierdos de hasta 10 mm. No se observa adenopatías hiliares ni axilares. Sin lesiones óseas de carácter destructivo.

Impresión:
Pequeñas adenopatías cervicales inferiores izquierdas y prevascular izquierda. Nódulos tiroideos.